Hallazgos: Árbol traqueobronquial permeable. Focos de vidrio esmerilado en todos los lóbulos pulmonares de predominio en LSD. Algunos focos de consolidación en los lóbulos inferiores, presencia de bandas parenquimatosas y algunas opacidades lineales irregulares en el aspecto posterior y mediastínico de lóbulos inferiores. Quiste enfisematoso en el LSD. Sin presencia de nódulos aspecto sospechoso. Corazón y grandes vasos de aspecto normal. Tronco de la arteria pulmonar mide 26 mm. Arco aórtico y aorta abdominal con calcificaciones en su pared. Ligamento arterioso calcificado. Pericardio de aspecto normal. No se observa derrame pleural. Linfonodos mediastínicos, hiliares y axilares menores de 10 mm. Pared torácica sin lesiones traumáticas ni infiltrativas. Tiroides de tamaño normal, presenta nódulo hipodenso de 13 mm en lóbulo derecho. Foco de enostosis en cuerpo vertebral de T10.
Impresión diagnóstica: Focos de consolidación y vidrio esmerilado bilaterales sospechosos de neumonía COVID. Ateromatosis aórtica.